Tomografía computada de tórax
Descripción de hallazgos: Árbol traqueo bronquial principal permeable. Enfisema centro - lobulillar y paraseptal difuso mayor hacia ambos ápices pulmonares. Opacidad en banda en el segmento anterior del lóbulo superior derecho de aspecto cicatricial. Nódulo solido de 10 mm en el segmento posterior del lóbulo superior derecho, con calcificaciones centrales, de aspecto benigno. No se observan imágenes de condensación. No se observan linfonodos mediastínicos aumentados de tamaño. Corazón de tamaño normal. Pericardio sin alteraciones. Grandes vasos mediastínicos de trayecto y calibre normales. Ateromatosis parcialmente calcificada, de aorta. Esqueleto torácico sin lesiones destructivas.
Impresión diagnóstica: Nódulo calcificado en lóbulo superior derecho. Enfisema pulmonar. Ateromatosis aortica.